INFORME DE TC DE TÓRAX

HALLAZGOS:
Enfisema en la pared torácica anterior, predominantemente a izquierda. Leve neumotórax bilateral. Escaso neumomediastino anterior y medio. Leve derrame pericárdico. Leve derrame pleural bilateral. Árbol traqueo-bronquial principal permeable, con calcificaciones parietales. Condensaciones atelectásicas bibasales, especialmente a nivel basal posterior derecho. Grandes vasos mediastínicos de diámetro conservado. Calcificaciones aorto-coronarias. Linfonodos mediastínicos de tamaño normal. Corazón de tamaño aumentado. Válvula protésica aórtica. Cambios postquirúrgicos en mediastino anterior, con escasa cantidad de líquido residual. Vía venosa central yugular interna derecha con extremo en tronco braquicefálico venoso derecho.

IMPRESIÓN:
Leve neumotórax bilateral y neumomediastino. Leve derrame pleural bilateral y escaso derrame pericárico. Condensaciones atelectásicas bibasales. Cardiomegalia. Ateromatosis cálcica aorto-coronaria. Cambios postquirúrgicos.